INFORME DE TC DE TÓRAX
DESCRIPCIÓN DE HALLAZGOS: Vía aérea central permeable, con algunas secreciones en el bronquio fuente izquierdo. Engrosamiento difuso de paredes bronquiales. Severo enfisema pulmonar de predominio centrolobulillar bilateral. No se observa nódulos pulmonares sospechosos. Derrame pleural laminar derecho y leve a izquierda, sin signos de complicación ni engrosamiento pleural. Atelectasia parcial de las regiones basales de los campos pulmonares, mayor a izquierda. Grandes vasos mediastínicos permeables y de calibre conservado, con extensas placas de ateroma parcialmente calcificadas aórticas y en troncos supraaórticos. Corazón de tamaño normal. No se observa derrame pericárdico. Linfonodos mediastínicos de tamaño normal. Hipercaptación de la mucosa del esófago distal, inespecífica. Nódulo tiroideo izquierdo hipodenso de 8 mm. Acuñamiento de la plataforma superior de L1.
IMPRESIÓN: Derrame pleural leve izquierdo y laminar derecho. Severo enfisema pulmonar. Ateromatosis aórtica y de troncos supraaórticos. Pequeño nódulo tiroideo izquierdo. Acuñamiento de L1.